Tomografía computada de tórax

Hallazgos:
Árbol traqueo-bronquial principal permeable. No se observa focos de condensación. No han aparecido nódulos pulmonares de carácter sospechoso. Superficies pleurales y pericárdica sin alteraciones. Corazón de tamaño normal. Grandes vasos mediastínicos de calibre y trayecto normales. Calcificaciones en la arteria coronaria izquierda. No se observan adenopatías mediastínicas ni hiliares. Esqueleto torácico sin lesiones traumáticas ni infiltrativas evidentes. Se ha retirado el reservorio de quimioterapia en la región pectoral derecha y su catéter.

Impresión diagnóstica:
Examen sin evidencias de diseminación de primario conocido. Ateromatosis coronaria.